Informe de TC de tórax
Hallazgos: Masa ubicada en mediastino superior y anterior, de bordes bien definidos, de 15 x 12 x 17 mm en sus diámetros transverso, anteroposterior, y longitudinal, respectivamente. Presenta densidad de partes blandas y escasas calcificaciones puntiformes en su espesor. La masa contacta la pared costal sin signos de invasión. Hacia medial, contacta extensamente con pericardio y vasos mediastínicos y supraaórticos. En relación con el tronco de la arteria pulmonar produce compresión de ésta y disminución de su calibre, sin invadirla. A nivel de los vasos supraaórticos, comprime y estenosa la vena braquiocefálica izquierda produciéndose paso de contraste filiforme a través de su lumen, sin poder establecer con certeza invasión de dicha estructura vascular. Corazón de tamaño normal. Aorta torácica de calibre y trayecto normal. No se observan linfonodos mediastínicos aumentados de tamaño. Árbol traqueo-bronquial principal permeable. Atelectasia parcial del lóbulo superior izquierdo secundario a la masa descrita y signos de edema intersticial. Atelectasia de segmentos basales del lóbulo inferior izquierdo con broncograma aéreo. No se observan nódulos sospechosos. Leve derrame pleural izquierdo. Leve derrame pericárdico. Linfonodos cervicales izquierdos levemente aumentados de tamaño. Esqueleto torácico sin lesiones traumáticas ni infiltrativas evidentes.
Impresión diagnóstica: Masa mediastínica de aspecto neoplásico que puede corresponder a un tumor de células germinales. Un linfoma o un timoma, que son parte del diagnóstico diferencial, parecen menos probables. Derrame pleural izquierdo y leve derrame pericárdico. Atelectasia parcial del lóbulo superior e inferior izquierdo. Indispensable estudio histológico.